Hallazgos: Árbol traqueo-bronquial principal permeable, con engrosamiento parietal bronquial difuso. No se identifican focos de condensación ni nódulos sospechosos. Enfisema centrolobulillar confluente extenso y paraseptal leve, de predominio hacia los lóbulos superiores, similar a estudio previo Bandas atelectásicas en la língula, lóbulo medio y basales del LID. No se observa derrame pleural ni neumotórax. Corazón de tamaño normal, sin derrame pericárdico. Calcificaciones coronarias. Grandes vasos mediastínicos de trayecto y calibre normales. Calcificaciones parietales aórticas y de vasos supraaórticos. No se observan linfonodos mediastínicos aumentados de tamaño. Linfonodos axilares levemente aumentados de tamaño No se observan lesiones óseas de aspecto agresivo ni traumático. En los segmentos visibles del abdomen se observan dos lesiones quísticas hepáticas, de igual tamaño respecto a estudio previo.
Impresión: Extenso enfisema pulmonar bilateral, similar a estudio previo. Ateromatosis aórtica, de vasos supraaórticos y coronarias.